Tomografía computada de tórax
Descripción de hallazgos: Arbol tráqueo bronquial principal permeable. En el parénquima pulmonar persiste compromiso difuso caracterizado por extenso engrosamiento liso de los septos interlobulillares, y del intersticio peribronco vascular, de distribución bilateral simétrica y mayor hacia los lóbulos inferiores. Han aparecido algunos focos de relleno alveolar subsegmentarios parchados en ambos lóbulos inferiores, algo mayor a derecha. Elementos hiperdensos de Pleurodesis en ambas cavidades pleurales las cuales muestran leve a moderado derrame asociado. Hay un extenso edema que compromete el tejido adiposo celular subcutáneo y mediastínico. Moderado derrame pericárdico. Corazón y grandes vasos mediastínicos de trayecto normal. Tronco de la arteria pulmonar de 27 mm de diámetro.
Impresión: Hallazgos compatibles con edema pulmonar y edema difuso del celular subcutáneo y tejido adiposo mediastínico. Leve a moderado derrame pleural bilateral. Los focos de relleno alveolar descritos son inespecíficos. Pueden estar en el contexto de edema pulmonar, sin embargo no se puede descartar compromiso infeccioso. Moderado derrame pericárdico.